TC de tórax

Hallazgos:
Traquea y bronquios principales permeables. Fenómenos atelectásicos en ambas bases. Leve focos peribronquiales en vidrio esmerilado hacia lóbulo inferior derecho de aspecto inflamatorio. No observo derrame ni engrosamientos pleurales. Corazón de tamaño conservado. Dilatación de la porción ascendente de la aorta torácica que alcanza 4 cm. No observo alteraciones significativas del pericardio. Nódulo tiroideo izquierdo de 23 mm.

Impresión:
Opacidades de aspecto inflamatorio peribronquiales en lóbulo inferior derecho. Dilatación de aorta ascendente. Atelectasia parcial de lóbulos inferiores.